Hallazgos: Numerosos nódulos pulmonares de distintos tamaños, distribuidos difusamente en ambos pulmones, en mayor número en los dos tercios inferiores. Los de mayor tamaño miden aproximadamente 15 mm de diámetro. Linfonodos mediastínicos aumentados de tamaño, paratraqueales, aortopulmonares y prevasculares. Los de mayor tamaño miden aproximadamente 2,5 cm de diámetro. Adenopatías confluentes con centro hipodenso cervicales inferiores bilaterales, de aproximadamente 4 cm de diámetro a derecha y 2,3 cm a izquierda. Adenopatías subcarinales, la mayor de aproximadamente 21 mm de diámetro. Adenopatías hiliares derechas de 7 mm de diámetro. Adenopatías paraesofágicas superiores, de aproximadamente 13 mm de diámetro. Adenopatías retrocrurales, la mayor de aproximadamente 18 mm de diámetro. En los segmentos visibles del abdomen se identifica un conglomerado de adenopatías retroperitoneales y en el ligamento gastrohepático.
Impresión: Nódulos pulmonares y adenopatías mediastinicas, retroperitoneales y cervicales. Pueden corresponder a desorden linfoproliferativo o a diseminación metastásica de un primario extrapulmonar.